Informe de TC de tórax
Hallazgos: Árbol traqueo-bronquial principal permeable. Numerosos nódulos pulmonares sólidos bilaterales, sin cambios significativos respecto a estudio previo. Los nódulos de mayor tamaño de 9 mm ubicados en la língula (imagen 142), segmento basal posterior del lóbulo inferior derecho (imagen 203) y en segmento basal posterior de lóbulo inferior izquierdo (imagen 240), sin cambios. No han aparecido nuevos nódulos. No se observan focos de condensación. Superficies pleurales y pericardio sin alteraciones. Corazón de tamaño normal. Calcificaciones coronarias. Grandes vasos mediastínicos de calibre y trayecto normales. Ateromatosis cálcica aórtica y de vasos supraaórticos No se identifican linfonodos mediastínicos ni hiliares aumentado de tamaño. Linfonodo parcialmente calcificado subcarinal. Esqueleto torácico sin lesiones infiltrativas evidentes. Hernia hiatal por deslizamiento. Riñón derecho de menor tamaño en su porción visible, sin cambios. Pequeñas calcificaciones en porción declive vesicular, sugerentes de litiasis.
Impresión diagnóstica: Control de Ca tiroideo operado, con nódulos pulmonares estables. Ateromatosis aortocoronaria. Colecistolitiasis.